Tomografía computada de tórax

Descripción de hallazgos:
Se cuenta con tomografía del 27 de mayo para comparar. En el hemitórax derecho, persiste derrame pleural de similar cuantía y condensación en el lóbulo inferior. Los tubos de drenaje no han cambiado de posición. El tubo de drenaje inferior se encuentra en el parénquima, sin relación con el residuo de derrame pleural visible. En el hemitórax izquierdo ha aumentado el derrame pleural, el que se encuentra loculado y se asocia a condensación atelectásica del lóbulo superior y el lóbulo inferior. Grandes vasos de calibre y configuración normal. Ateromatosis aórtica. Corazón sin variaciones. No se observa linfonodos hiliares o mediastínicos aumentados de tamaño. No se observan colecciones mediastínicas.

Impresión:
Condensación y leve derrame pleural derecho, sin cambios al comparar con estudio previo. Importante derrame pleural izquierdo loculado.